TOMOGRAFÍA COMPUTADA DE TÓRAX
HALLAZGOS: Árbol tráqueo-bronquial principal permeables. En inspiración la traquea y los bronquios son de calibre normal. En espiración forzada la traquea es de calibre normal. El bronquio derecho disminuye su calibre anteroposterior desde 8 a 2 mm. A izquierda el calibre es de hasta 5 mm en espiración. No se observan signos de atrapamiento aéreo. Grandes vasos mediastínicos de trayecto y calibre normal. Pulmones bien insuflados, sin imágenes de condensación ni nódulos. No se observa derrame pleural. No se observa linfonodos mediastínicos aumentados de tamaño. Corazón de tamaño normal.
IMPRESIÓN: Dismnución de calibre del bronquio fuente derecho con maniobras de espiración forzada.